HALLAZGOS: Arbol tráqueo bronquial principal permeable. No se observa focos de condensación en el parénquima pulmonar. Pequeños nódulos pulmonares de 3 mm. en lóbulo superior derecho, sin variaciones respecto a examen previo. No se identifica derrame pleural. Aorta permeable, de calibre conservado, con algunas placas de ateroma calcificadas. No se observa linfonodos mediastínicos mayores de 10 mm. de diámetro. Corazón de tamaño normal. No se observa derrame pericárdico.
IMPRESIÓN: Nódulos pulmonares en el lóbulo superior derecho, sin variaciones significativas. Leve ateromatosis cálcica de la aorta.